TOMOGRAFÍA COMPUTADA DE TÓRAX
DESCRIPCIÓN DE HALLAZGOS: Árbol traqueo-bronquial principal permeable. No identifico imágenes de condensación ni nódulos. Se identifican algunos linfonodos intrapulmonares poligonales en el lóbulo superior derecho y en la cisura oblicua izquierda. Superficies pleurales y pericardio sin alteraciones. Corazón de tamaño normal. Grandes vasos mediastínicos de calibre y trayecto conservados. No identifico linfonodos mediastínicos aumentado de tamaño. Adenopatías axilares bilaterales la mayor mide 14 mm en el eje menor a derecha. Esqueleto torácico sin lesiones óseas traumáticas ni destructivas evidentes.
IMPRESIÓN DIAGNÓSTICA: Examen sin hallazgos sugerentes diseminación en el tórax. Pequeñas adenopatías axilares bilaterales.